TC de tórax
Descripción de hallazgos: Se obtiene adecuado contraste en arteria pulmonar y ramas principales. No se identifican defectos de llene compatibles con tromboembolismo pulmonar. Tronco de la arteria pulmonar de calibre normal, mide 25 mm. La rama derecha de la arteria pulmonar algo prominente, mide 25 mm. Restantes grandes vasos mediastínicos de calibre normal. Placas ateromatosas calcificadas en aorta y troncos vasculares supraaórticos. Dilatación de arterias bronquiales bilaterales, las mayores a derecha que hasta 4 mm. Corazón de tamaño normal, con adecuada relación de las cámaras ventriculares. Vía aérea central principal permeable. Engrosamiento bronquial difuso. Extenso enfisema pulmonar centroacinar sustancial y paraseptal, con distorsión de la arquitectura pulmonar y algunas bullas apicales, la mayor a derecha de hasta 7 cm. Algunas áreas del parénquima pulmonar, particularmente hacia los lóbulos superiores, muestran menor representación vascular. No identifico focos de condensación ni nódulos mayores de 6 mm. Nódulo calcificado en lóbulo superior izquierdo de 5 mm. Retículo bilateral y engrosamiento de los septos de distribución predominante basal subpleural, con algunas bronquiolectasias y leve vidrio esmerilado. No se observa panalización. Adenopatías hiliares bilaterales, paratraqueal inferior izquierda y subcarinales de hasta 13 mm. Esqueleto torácico sin lesiones agresivas evidentes. Aparente engrosamiento del esófago torácico distal, parcialmente valorable en este estudio sin fase venosa, que puede corresponder a hernia hiatal y varices periesofágicas. Signos de daño hepático crónico asociado a esplenomegalia, dilatación de vasos epigástricos y periesofágicos. Calcificaciones en relación a la pared gástrica ¿material de embolización o calcificaciones vasculares? ¿Lesión calcificada?
Impresión: Estudio negativo para tromboembolismo pulmonar Extenso enfisema pulmonar. Signos de compromiso intersticial de extensión limitada y sin caracteres de especificidad, aunque puede estar relacionado con el habito tabáquico. Ateromatosis aórtica y de vasos supraaórticos. Dilatación de arterias bronquiales. Adenopatías hiliares y mediastínicas. Daño hepático crónico, con signos de hipertensión portal, shunts porto sistémicos y esplenomegalia.